TC de tórax
Hallazgos: Reservorio quimioterapia en región pectoral derecha con su extremo distal en vena braquiocefálica derecha Árbol traqueo-bronquial principal permeable. No se observan imágenes de condensación ni nódulos sospechosos. Banda atelectásica subsegmentaria en língula. Superficies pleurales y pericardio sin alteraciones. Corazón de tamaño normal. Grandes vasos mediastínicos de trayecto y calibre normales. Se observan calcificaciones parietales en arco aórtico. No se observan linfonodos mediastínicos aumentados de tamaño Esqueleto torácico sin lesiones traumáticas ni infiltrativas
Impresión: Sin evidencias de diseminación intratorácica Ateromatosis aórtica.